TC de tórax
Hallazgos: Tráquea y bronquios principales permeables. No se observa foco de condensación. Persistencia de los nódulos descritos en examen previo, los que se observan estables, de 7 mm en segmento basal lateral del LII (Imagen 239, serie 3) y de 3mm en segmento basal lateral del LID (Imagen 253). Existen otros nódulos pulmonares calcificados, benignos. Opacidades de aspecto reticular fino bibasales asociadas a vidrio esmerilado y algunas bronquiolectasias por tracción mediales, que impresionan haber disminuido con respecto a estudio previo. Opacidades lineares de aspecto atelectásicas en lingula y en porciones mediales del gegmento superior de los lobulos inferiores. Áreas discretas de enfisema paraseptal. Grandes vasos mediastínicos de calibre y trayecto normal. Corazón aumentado de tamaño. No se observa linfonodos aumentados de tamaño. Cambios quirúrgicos de esófago - entero anastomosis. No se observa lesiones óseas infiltrativas ni traumáticas. Cambios degenerativos en columna dorsal.
Impresión: Nódulos pulmonares bilaterales, inespecíficos, sin cambios con respecto a estudio previo. Los signos sugerentes de enfermedad pulmonar intersticial han disminuido con respecto a estudio previo. Enfisema pulmonar leve. Cardiomegalia.